HALLAZGOS:
Árbol tráqueo-bronquial principal permeable. Grandes vasos mediastínicos de trayecto y calibre normal. Escaso enfisema paraseptal y centroacinar en ambos lóbulos superiores. Opacidades lineales parenquimatosas en ambos vértices pulmonares de aspecto residual, asociadas a pequeños nódulos calcificados sin variación de tamaño con respecto a estudio previo. Las opacidades periféricas posteriores bilaterales no presentan cambios significativos e impresionan corresponder a fenómenos hipoventilatorios, dado que ya no se observan con el paciente en prono. No se observa derrame pleural. No se observa linfonodos mediastínicos aumentados de tamaño. Corazón de tamaño normal.

IMPRESIÓN:
Enfisema pulmonar y lesiones de aspecto residual en los lobulos superiores. Nódulos calcificados de aspecto benigno.